Tomografía computada de tórax

Hallazgos:
Extenso enfisema pulmonar centrolobulillar y panlobulillar, mayor en las regiones superiores. Neumotórax izquierdo moderado que se extiende en aproximadamente un 30% del volumen pulmonar. Leve derrame pleural izquierdo. En lóbulo medio se identifica un nódulo lobulado de 14 mm de diámetro y en el lóbulo inferior derecho una masa ovalada, de 6.9 x 3.8 cm en el plano axial con imágenes aéreas en su espesor que pueden corresponder a áreas de enfisema o necrosis. Engrosamiento bronquial basal bilateral. Grandes vasos del mediastino de trayecto y calibre conservado. Corazón aumentado de tamaño. Linfonodos mediastínicos de tamaño normal. Adenopatias hiliares derechas. Masa en el mediastino posterior en íntima relación con el trayecto del esófago de 6.1 x 3.3 cm de diámetro, de aspecto neoplásico que contacta con la pared de la aurícula izquierda, sin observarse un claro plano de clivaje con ésta. Extenso neumomediastino que alcanza hasta la región cervical derecha. No se observan lesiones óseas destructivas.

Impresión:
Masa esofágica de aspecto neoplásico. Extenso neumomediastino. Masa pulmonar y nódulo pulmonar derecho de aspecto neoplásico. Moderado neumotórax izquierdo y leve derrame pleural.